Hallazgos: Árbol traqueobronquial principal permeable. No se identifican focos de condensación, ni nódulos sospechosos. No se observa derrame pleural. Pericardio sin alteraciones. Grandes vasos mediastínicos de trayecto y calibre normales. Corazón de tamaño normal. No se observan adenopatías mediastínicas ni hiliares Esqueleto torácico sin lesiones de aspecto infiltrativo ni destructivas evidentes. Sonda enteral con extremo distal infradiafragmático. Nódulo tiroideo izquierdo de 5 mm.
Impresión: Pequeño nódulo tiroideo izquierdo.